TOMOGRAFÍA COMPUTADA DE TÓRAX
HALLAZGOS: Vía aérea principal permeable. Masa sólida pulmonar periférica en el segmento basal posterior del lóbulo inferior derecho, de bordes irregulares, de límites parcialmente definidos, que mide aproximadamente 71 x 46 mm en sus diámetros mayores y contacta la superficie pleural. Imagen nodular sólida paracisural derecha de 19 mm. nodulos de 4 y 7 mm en el LSD. Enfisema pulmonar paraseptal y centrolobulillar bilateral. Opacidades reticulares pulmonares bilaterales, de predominio periférico y basal, asociadas a bronquiectasias y bronquiolectasias por tracción. No se observa panalización como rasgo predominante. Líquido pleural laminar derecho. Grandes vasos mediastínicos de calibre conservado. Corazón de tamaño normal. Calcificaciones en arterias coronarias. Linfonodos mediastínicos prevasculares, paratraqueales inferiores bilaterales, subaórticos y subcarinales de hasta 20 mm en esta última ubicación. Linfonodos hiliares derechos de hasta 18 mm. Pequeña hernia hiatal por deslizamiento.
IMPRESIÓN: Masa pulmonar en lóbulo inferior derecho de aspecto neoplásico. Nódulos pulmonares derechos. Enfermedad pulmonar difusa con elementos de fibrosis, con patrón de posible UIP. Enfisema pulmonar. Adenopatías mediastínicas bilaterales e hiliares derechas. Ateromatosis cálcica aórtica y de arterias coronarias.